Informe de TC de tórax

Descripción de hallazgos:
Examen técnicamente adecuado, con buena opacificación de la arteria pulmonar y sus ramas. No se observan defectos de llene en el árbol arterial pulmonar compatibles con trombos. Tronco de la arteria pulmonar de 26 mm de diámetro. Cámaras cardiacas de tamaño conservado, con relación VD/VI < 1. Grandes vasos mediastínicos sin alteraciones. No se observan linfonodos mediastínicos aumentados de tamaño. Superficies pleurales y pericardio sin alteraciones. Árbol traqueo-bronquial principal permeable. Pulmones sin imágenes de condensación ni nódulos sospechosos. Opacidad en vidrio esmerilado de bordes mal definidos en el segmento apical del lóbulo superior izquierdo de aspecto cicatricial. Esqueleto torácico sin lesiones traumáticas. Vesícula parcialmente distendida con imágenes parcialmente calcificadas en su interior sugerentes de cálculos.

Impresión:
Examen sin evidencias de tromboembolismo pulmonar. Opacidad en vidrio esmerilado mal definida en el LSI, de aspecto cicatricial. Colecistolitiasis.